Informe de TC de tórax

Hallazgos:
Moderado neumotórax izquierdo. Catéter pigtail en la región basal del espacio pleural izquierdo. Atelectasia y condensación del lóbulo inferior izquierdo Leve derrame pleural derecho, con condensación y atelectasia parcial de segmentos basales del LID. . Aparición de opacidad en vidrio esmerilado de 20 mm en segmento anterior del lóbulo superior derecho y dos pequeños nódulos periféricos. Pequeñas opacidades centrolobulillares con morfología en árbol en brote en segmento posterior del lóbulo superior derecho. Tráquea y bronquios principales permeables. Corazón de tamaño normal. No se observa derrame pericárdico. Grandes vasos mediastínicos de trayecto y calibre normal. Leve ateromatosis cálcica aórtica. No se observan adenopatías mediastínicas. Algunos linfonodos mediastínicos calcificados. Nódulo subcutáneo de 12 mm en la pared torácica anterior izquierda, que ha aumentado de tamaño. Marcapasos en la región pectoral izquierda con electrodos continuos con extremos distales en aurícula y ventrículo derechos. Reservorio de quimioterapia en región pectoral derecha con extremo distal en vena cava superior. Leve enfisema de partes blandas de la pared torácica izquierda.

Impresión:
Opacidad en vidrio esmerilado y pequeños nódulos pulmonares derechos, que pueden ser de origen inflamatorio. Moderado neumotórax izquierdo. Atelectasia completa del lóbulo inferior izquierdo y parcial del lóbulo inferior derecho. Leve derrame pleural derecho. Nódulo subcutáneo de pared torácica izquierda en crecimiento.